Informe de TC de tórax

Descripción de hallazgos:
Tubo endotraqueal en posición baja, a 10 mm de la carina. Impactación mucosa bronquial a derecha a nivel del bronquio intermedio, con permeabilidad de sus ramas hacia distal. Extensa consolidación pulmonar bilateral, que predomina en áreas posición-dependientes, con reducción del volumen de los lóbulos inferiores y que se asocia a mútiples focos de condensación y en vidrio esmerilado de los lóbulos superiores. Estos últimos han disminuido respecto al estudio de hace 5 días. Se ha agregado hemotórax derecho moderado, con nivel del hematocrito, sin evidencia de sangrado activo. También ha aparecido mínimo derrame pleural izquierdo, sin características de hemotórax. Corazón aumentado de tamaño. Disminución del derrame pericárdico, actualmente presenta un grosor máximo de 6 mm. Grandes vasos mediastínicos de trayecto y calibre normales. Se observa gran hematoma cervical de los espacios carotídeos y visceral que se extiende hacia el mediastino paratraqueal derecho hasta el nivel de la carina, no presente en estudio previo. Múltiples adenopatías cervicales, supraclaviculares, axilares, retropectorales y mediastínicas sin cambios. Fractura esternal reciente sin cambios. Vías venosas centrales yugulares derechas e izquierdas con sus extremos en atrio derecho. Catéter de ECMO con extremo en vena cava inferior. Sonda de alimentación con extremo en región subcardial. Extenso edema del tejido celular subcutáneo de la pared torácica de mayor cuantía que en estudio previo.

Impresión:
Moderado hemotórax derecho. Disminución de las opacidades pulmonares. Gran hematoma cervical con extensión intratorácica.